Informe de TC de tórax
Hallazgos: Árbol traqueo-bronquial principal permeable. Ascenso diafragmático derecho. No se observan imágenes de condensación. Atelectasias subsegmentarias lingular y del basal posterior del LII. Banda atelectásica del segmento basal anterior del LID. Escasas opacidades en vidrio esmerilado en bases pulmonares, mayor a derecha, asociadas imágenes microquisticas. Nódulos pulmonares sólidos bilaterales, ubicados principalmente en segmentos basales de lóbulos inferiores, el de mayor tamaño mide 8 mm, en segmento basal lateral del LII (Imagen 130). Enfisema paraseptal principalmente en lóbulos superiores. Corazón de tamaño normal. Placas de ateromas calcificadas en la pared aórtica, arterias coronarias y subclavia izquierda. Calcificaciones valvulares aórticas. Grandes vasos mediastínicos de calibre y trayecto conservado. Linfonodos paracardiacos bilaterales y prevascular derecho (anterior a la vena cava superior) de hasta 7 mm. Nódulo sólido denso de 15 mm en el eje mayor, de contornos suavemente lobulados, ubicado en el tejido adiposo mediastínico anterior, a la altura de la vena pulmonar inferior izquierda (imagen 89). No se observan lesiones destructivas en el esqueleto torácico. Nódulos hipodensos tiroideos bilaterales, a derecha con una calcificación puntiforme.
Impresión: Nódulos pulmonares bilaterales, sugerentes de implantes secundarios. Adenopatías mediastínicas y nódulo mediastínico anterior, que puede corresponder a adenopatía o a lesión de origen tímico. Enfisema pulmonar. Las opacidades en vidrio esmerilado basales derechas pueden corresponder a neumonia descamativa o a cambios fibróticos. Ateromatosis aortocoronaria y vasos supraaórticos.